Hallazgos:
Árbol traqueobronquial principal permeable. Pulmones adecuadamente insuflados, sin imágenes de condensación ni nódulos pulmonares mayores de 3 mm. Pequeños nódulos de 2 mm en lóbulo inferior derecho, uno en el segmento superior y otro en segmento basal medial (imágenes 119 y 177 respectivamente), inespecíficos. Tenues opacidades en bases pulmonares en relación a la língula, lóbulo medio y lóbulo inferior izquierdo, de aspecto atelectásico. Superficies pleurales y pericardio sin alteraciones. Corazón de tamaño normal. Grandes vasos mediastínicos de trayecto y calibre normal. Linfonodos mediastínicos y axilares menores a 10 mm. Esqueleto torácico sin lesiones infiltrativas ni traumáticas evidentes. Cambios degenerativos en columna dorsal.

Impresión diagnóstica:
Estudio sin hallazgos patológicos significativos. Pequeños nódulos pulmonares, inespecíficos y que en ausencia de factores de riesgo no suponen mayor seguimiento.